Informe de TC de tórax
Hallazgos: Se observa significativa disminución de focos de condensación y densidades centrolobulillares. Pequeños nódulos subpleurales menores a 4 mm, sin cambios. Nódulos calcificados en língula. No se observa derrame pleural. Grandes vasos mediastínicos de trayecto y calibre normales. Ateromatosis aórtica. Corazón de tamaño normal. Escasas calcificaciones en las paredes aórticas. Linfonodos mediastínicos de tamaño normal.
Impresión: Disminución de los focos de relleno alveolar bilaterales, compatible con cuadro infeccioso en resolución. Ateromatosis aórtica.